HALLAZGOS: Árbol tráqueo-bronquial principal permeable. Grandes vasos mediastínicos de trayecto y calibre normal. Pulmones bien insuflados, sin imágenes de condensación ni nódulos. Opacidad focal pulmonar alargada parcialmente calcificada en lóbulo superior derecho, sin cambios con respecto a examen previo. No se observa derrame pleural. No se observa linfonodos mediastínicos aumentados de tamaño. Corazón de tamaño normal.
IMPRESIÓN DIAGNÓSTICA: Examen sin evidencias actuales de diseminación intratorácica.